HALLAZGOS: Cambios post quirúrgicos de lobectomía superior derecha. Árbol traqueo-bronquial principal permeable. Disminución de calibre del bronquio para el lóbulo medio sin cambios. Severo enfisema buloso paraseptal y centrolobulillar, sin cambios. Múltiples nódulos pulmonares, de bordes espiculados, con distribución al azar. El de mayor tamaño, de 28 mm no presenta cambios. Algunos nódulos han aumentado de tamaño, especialmente a izquierda, por ej un nódulo que medía 6 mm actualmente mide 8 mm (imagen 76) y otro de 7 mm, mide 10 mm. Opacidades reticulares y bronquiolectasias por tracción periféricas pulmonares derechas, sin cambios. Superficies pleurales sin alteraciones significativas. Calcificaciones pleurales izquierdas sin cambios. Corazón de tamaño normal. Leve derrame pericárdico, sin cambios. Dilatación de la aorta descendente y de la arteria pulmonar derecha. El resto de los grandes vasos mediastínicos son de trayecto y calibre conservado. Placas de ateroma parcialmente calcificadas aórtica, tronco supraaórtico y coronarias. No se identifica linfonodos mediastínicos aumentados de tamaño. Esqueleto torácico sin lesiones destructivas.
IMPRESIÓN: Control de nódulos pulmonares bilaterales, con aumento de tamaño de algunos de ellos, especialmente a izquierda. Severo enfisema buloso asociado a elementos de fibrosis, sin cambios.